Tomografía computada de tórax

Descripción de hallazgos:
Árbol traqueobronquial principal permeable. Engrosamiento parietal bronquial difuso. No se observa foco de condensación. Masa central en el segmento apicoposterior del LSI, que mide aproximadamente 62 x 80 x 93 mm, de bordes irregulares, con realce heterogéneo y centro hipodenso de aspecto necrótico, rodeada de vidrio esmerilado y engrosamiento septal, amputa el bronquio y los vasos para dicho segmento, retrae la superficie pleural y se extiende al tejido adiposo del mediastino superior, también hacia el segmento superior del lóbulo inferior izquierdo, cruzando la cisura mayor. La masa envuelve la arteria pulmonar izquierda, disminuye el calibre de la vena pulmonar superior izquierda y contacta el arco aórtico y el segmento proximal de la aorta descendente, sin invadirlos, hay desarrollo de pequeñas colaterales sistémico - pulmonares hacia la izquierda. Nódulos pulmonares sólidos en el segmento basal posterior del LII (imágenes 268 y 294) de 5 y 10 mm, respectivamente. Enfisema paraseptal y centroacinar moderado. Engrosamiento pleuroparenquimatoso apical pulmonar bilateral, mayor a derecha. No se observa derrame pleural ni pericárdico. Corazón de tamaño normal. Ateromatosis de vasos supraaórticos y aorta leve. Adenopatías paraaórtica, paratraqueales inferiores izquierdas e hiliares izquierdas hasta 10 mm. Esqueleto óseo sin lesiones de aspecto infiltrativo. Secuelas de fracturas costales anteriores derechas. Quiste renal izquierdo.

Impresión:
Masa pulmonar en el LSI, según lo descrito, de aspecto neoplásico. Nódulos pulmonares sólidos en el LII, que pueden corresponder a implantes secundarios. Adenopatías mediastínicas e hiliares izquierdas. Moderado enfisema pulmonar.